Tomografía computada de tórax

Hallazgos:
Examen técnicamente adecuado, con buena opacificación de la arteria pulmonar y sus ramas. No se observan defectos de llene en el árbol arterial pulmonar compatibles con trombos. Tronco de la arteria pulmonar de 22 mm de diámetro. Relación VD/VI < 1. Ambos valores en rango normal. Masa sólida, de menor tamaño respecto a examen previo (actualmente mide aproximadamente 13 cms y previamente 17 cms en sus ejes mayores), que compromete gran parte de los tejidos blandos de la pared torácica y del mediastino anterior, que envuelve el esternón y los arcos costales anteriores sin producir de osteolisis, con extensas áreas hipodensas en su interior, compatible con fenómenos de necrosis.. Acentuada disminución de linfonodos supraclaviculares, cervicales, mediastínicos superiores y paravertebrales, estos últimos, el mayor de 13 mm en su eje longitudinal supraclavicular derecho (previamente 22 mm). Grandes vasos mediastínicos sin alteraciones. Corazón de tamaño normal. Actualmente no se observa derrame pleural ni pericárdico Árbol traqueo-bronquial principal permeable. Pulmones adecuadamente insuflados. Opacidades mal delimitadas en ambos lóbulos superiores y segmentos basales posterior y lateral del lóbulo inferior izquierdo, asociado a pequeños nódulos centrolobulillares y algunas “áreas en árbol en brote”. Engrosamiento del intersticio axial y periférico, sin áreas de fibrosis, no visualizado en estudio previo.

Impresión:
Examen sin evidencias de tromboembolismo pulmonar. Enfermedad de via aerea pequeña dada por opacidades pulmonares asociadas a nódulos centrolobulillares que pueden estar en el contexto de bronquiolitis infecciosa como primera probabilidad. Engrosamiento del intersticio axial y periférico que puede corresponder a edema intersticial. Masa sólida de la pared torácica y del mediastino anterior con extensas áreas de necrosis, de menor tamaño respecto a examen previo. Disminución de tamaño de adenopatías supraclaviculares, mediastínicas y paravertebrales, respecto a examen previo.